INFORME DE TC DE TÓRAX
HALLAZGOS: Vía aérea principal permeable. No se observa focos de condensación. Nódulo pulmonar sólido de 6 mm en el segmento basal lateral del lóbulo inferior izquierdo. Trazas de enfisema pulmonar centroacinar. No se observa derrame pleural. La aorta ascendente está levemente dilatada, mide 40 mm, no presenta placas de ateroma calcificadas. Algunas calcificaciones en el arco aórtico y en la porción sinusal de la aorta, así como en los velos valvulares. Tronco de la arteria pulmonar de calibre conservado, mide 28 mm. Corazón de tamaño normal, no se observa derrame pericárdico. Calcificaciones en arterias coronarias. No se observaron adenopatías. Sin lesiones óseas de carácter agresivo. Distancia mínima del pericardio con la tabla interna del esternón de 9 mm. Cálculos calcificados en el lumen de la vesícula biliar.
IMPRESIÓN: Nódulo pulmonar del lóbulo inferior izquierdo, de naturaleza indeterminada. Leve dilatación de aorta ascendente. Ateromatosis aortocoronaria. Colelitiasis. Enfisema pulmonar.